Informe de TC de tórax
Descripción de hallazgos: Cambios postquirúrgicos en hemitórax derecho, compatibles con lobectomía inferior derecha. Clips quirúrgicos en hilio derecho, y engrosamiento de la pared torácica inferior - Posterior a derecha. Vía aérea principal permeable. Derrame pleural densidad heterogénea y con algunas burbujas de gas en el espacio postneumonectomía inferior derecho de moderada cuantía. No se demostró evidencia de fístula broncopleural en este estudio. Bandas parenquimatosas arciformes del segmento anterior del LSD y del lóbulo medio. Enfisema centrolobulillar confluente y paraseptal sustancial, sin cambios. No se observan focos de condensación ni nódulos sospechosos. Corazón de tamaño normal. Calcificaciones de la arteria coronaria izquierda. No se observa derrame pericárdico. Grandes vasos mediastínicos de calibre normal. Calcificaciones parietales del arco aórtico. Linfonodo paratraqueal inferior derecho prominente, mide 11 mm de diámetro menor, sin cambios respecto a estudio previo. Esqueleto torácico sin lesiones traumáticas ni destructivas. Cambios degenerativos de la columna dorsal. Nódulo suprarrenal izquierdo, con características de adenoma, sin cambios de tamaño ni densidad.
Impresión: Cambios post quirúrgicos compatibles con lobectomía inferior derecha. Moderado hidroneumotórax de espacio postneumonectomía inferior derecho.